Tomografía computada de tórax

Hallazgos:
Árbol tráqueo-bronquial principal permeable. Pulmones sin imágenes de condensación. No se observan nódulos mayores a 3 mm. Derrame pleural laminar a izquierda. No se observan linfonodos mediastínicos aumentados de tamaño. Linfonodos supraclaviculares izquierdos de hasta 13 mm. Corazón de tamaño normal. Grandes vasos mediastínicos de trayecto y calibre normales.

Impresión:
Linfonodos supraclaviculares izquierdos levemente aumentados de tamaño. Derrame pleural laminar izquierdo.